TC de tórax

Descripción de hallazgos:
Árbol tráqueo-bronquial principal permeable. Como variante anatómica se identifica cisura azygos Grandes vasos mediastínicos de trayecto y calibre normal. Pulmones bien insuflados, sin sombras de condensación. Se observan nódulos en los siguientes segmentos: Posterior del LSD: 6 mm. Segmento lateral del LM que mide 6 mm. Basal anteromediall del LII, que mide 6 mm. Nódulos cisurales bilaterales. No se observa derrame pleural. No se observa linfonodos mediastínicos aumentados de tamaño. Corazón de tamaño normal.

Impresión:
Nodulos pulmonares de naturaleza indeterminada que se sugiere controlar.